Informe de TC de tórax

Hallazgos:
Vía aérea principal permeable. No se observan imágenes de condensación. No se observa derrame pleural ni neumotórax. Aorta de calibre conservado, con placas de ateroma parcialmente calcificadas parietales. El tronco de la arteria pulmonar mide aproximadamente 31 mm. Corazón de tamaño normal. Calcificaciones en arterias coronarias. Linfonodos mediastínicos de tamaño normal. Reservorio de quimioterapia en pared torácica anterior izquierda con catéter con extremo en tronco venoso braquiocefálico izquierdo. Alambres de cerclaje esternales continuos.

Impresión:
Ateromatosis cálcica aórtica y coronaria. Aumento de calibre de la arteria pulmonar.